DESCRIPCIÓN DE HALLAZGOS:
Pulmones bien insuflados, sin imágenes de condensación ni nódulos. Árbol tráqueo-bronquial principal permeable. Aorta de calibre y trayecto normal. Arteria pulmonar presenta un diametro de 33 mm. No se observa linfonodos mediastínicos aumentados de tamaño. Corazón de tamaño normal. Fractura de novena costilla derecha con signos de consolidación. Linea venosa con extremo distal en vena subclavia izquierda. Disminución difusa de la atenuación del hígado, compatible con esteatosis.

IMPRESIÓN:
No se observan imágenes de compromiso infeccioso pulmonar. Arteria pulmonar dilatada. Fractura costal derecha con signos de consolidación.